TOMOGRAFÍA COMPUTADA DE TÓRAX
HALLAZGOS: Árbol traqueo permeable, con algunas secreciones en tráquea inferior y algunos bronquios lobares. El compromiso intersticial fibrosante, caracterizado por retículo subpleural con gradiente ápico basal asociado algunas bronquiectasias, bronquiolectasias por tracción, mantiene similar extensión, no ha aparecido panalización. Ha aparecido una masa de partes blandas de ubicación subpleural, que compromete el segmento basal lateral del lóbulo inferior izquierdo, con obliteración del bronquio para el segmento lateral a 3 cm de su origen (3 mm), La lesión de forma redondeada y lobulada, realza con el uso de medio de contraste, mide 56 x . 63 mm. en el plano axial. Esta lesión se apoya sobre el diafragma y sobrepasa los límites de este en un área de 5 x 3 cm No se identifican focos de condensación ni otros nódulos. Placas calcificadas pleurales derechas no presentan cambios significativos. No se identifica derrame pleural ni pericárdico. Corazón de tamaño normal. Algunas calcificaciones coronarias. Han aparecido adenopatías Grandes vasos mediastínicos de calibre normal, de la arteria carótida izquierda nace de del tronco braquiocefálico. Algunas placas ateromatosas aórticas. Han aparecido adenopatías hiliares izquierdas de hasta 21 mm de diámetro menor. en el mediastino se observan cambios aumentados de tamaño, sin embargo sin cambios al comparar con el estudio anterior. Adenopatía hiliar derecha de 10 mm , no comparable con el estudio anterior No se identifican lesiones óseas traumáticas ni destructivas en el tórax.
IMPRESIÓN: Masa de aspecto neoplásico en el lóbulo inferior izquierdo con signos de invasión limitada del diafragma. Adenopatías hiliares ipsilaterales. Ganglios mediastínicos levemente aumentados de tamaño, sin cambios. Signos de enfermedad intersticial fibrosante con características de posible UIP, versus asbestosis sin variaciones.